Informe de TC de tórax
Hallazgos: Árbol tráqueo-bronquial principal permeable. Grandes vasos mediastínicos de trayecto y calibre normal. Nódulo de 2 mm de diámetro en el segmento basal lateral del lóbulo inferior derecho. Nódulo de 2 mm de diámetro en el segmento basal anterior del lóbulo inferior derecho, ambos sin variaciones. Se identifica otro nodulo de 2 mm en el segmento apicoposterior del lobulo superior izquierdo que en analisis retrospectivo ya era visible en examen previo, también sin variaciones. No se observa derrame pleural. No se observa linfonodos mediastínicos aumentados de tamaño. Corazón de tamaño normal.
Impresión: Pequeños nódulos pulmonares de naturaleza indeterminada, estables en tamaño.